Hallazgos:
Tráquea y bronquios principales permeables y de calibre conservado. En el parénquima pulmonar no se observan focos de condensación ni nódulos. Superficies pleurales normales. Grandes vasos de configuración y calibre conservado. Corazón de tamaño normal. No se observan linfonodos hiliares o mediastínicos aumentados de tamaño. En la región posterior de la pared torácica derecha se observa una lesión de la estirpe lipomatosa, tabicada, que mide 7 x 3,2 cm, de contornos bien definidos, con algunos septos finos en su interior, que luego del uso de contraste endovenoso no presenta captación significativa. Esta lesión se encuentra en el plano profundo subaponeurótico, en el músculo dorsal ancho No se observan otras lesiones definidas en este estudio.

Impresión:
Lesión de la estirpe lipomatosa intramuscular de la pared torácica derecha.